TOMOGRAFÍA COMPUTADA DE TÓRAX
DESCRIPCIÓN DE HALLAZGOS: Tráquea y vía aérea principal permeables. Pulmones bien insuflados, sin identificarse focos de condensación evidentes. Nódulo de 3.5 mm, ubicado en el segmento lingular superior. Nódulo de 3.8 mm. en el segmento anteromedial del LII Nódulo calcificado de 2 mm de diámetro mayor en el segmento apical del LSD Nodulo de 2 mm en el segmento posterior del LSD. No se identifica derrame pleural ni neumotórax. No se identifican linfonodos mediastínicos aumentados de tamaño. Grandes vasos mediastínicos de morfología normal, con tronco de la arteria pulmonar de calibre normal, que mide 2.5 mm. Ateromatosis aórtica. Corazón de tamaño normal, sin derrame pericárdico.
IMPRESIÓN: Nódulos pulmonares bilaterales de aspecto indeterminado.